Hallazgos:
Árbol traqueo-bronquial principal permeable. Atelectasia subsegmentaria en la língula y en la base izquierda. No se observan imágenes de condensación ni nódulos. Engrosamientos pleurales posteriores bilaterales. Pericardio sin alteraciones. Corazón de tamaño normal. Grandes vasos mediastínicos de trayecto y calibre normales. No se observan linfonodos mediastínicos aumentados de tamaño. Esqueleto torácico sin lesiones traumáticas ni infiltrativas evidentes.

Impresión diagnóstica:
Atelectasias subsegmentarias. Engrosamientos pleurales posteriores bilaterales.